TC de tórax

Hallazgos:
Vía aérea principal permeable. No se observa focos de condensación. Los pequeños nódulos pulmonares que se controlan permanecen estables en número y tamaño. Derrame pleural laminar izquierdo. Extensos defectos de llene y dilatación en ramas de la arteria pulmonar del lóbulo inferior derecho compatibles con trombos. Tronco de la arteria pulmonar de calibre normal. Corazón con relación VD/ VI levemente mayor de 1, ya presente en estudio previo. No se observa derrame pericárdico. Dilatación de aorta ascendente. Arteria subclavia derecha aberrante, como variante anatómica. Calcificaciones parietales aórticas y de troncos supraaórticos. Reservorio en hemitórax derecho con extremo distal de catéter en vena braquiocefálica derecha. Signos de trombosis venosa crónica yugular interna braquiocefálica y subclavia izquierdas, conocidas. Secuelas de fracturas costales bilaterales y pequeñas imágenes osteolíticas costales anteriores derechas, presentes en estudio previo..

Impresión:
Tromboembolismo pulmonar lobar derecho, de aspecto agudo. Resto sin variaciones significativas.